TOMOGRAFÍA COMPUTADA DE TÓRAX

HALLAZGOS:
Vía aérea principal permeable. No se observan imágenes de condensación. Finas bandas atelectásicas en el lóbulo inferior izquierdo. Nódulos pulmonares bilaterales, algunos de ellos subpleurales, todos menores de 4 mm. No se observa derrame pleural ni neumotórax. Grandes vasos mediastínicos de trayecto y calibre normales. Corazón de tamaño normal. Linfonodos mediastínicos, cervicales y axilares de hasta 10 mm. Glándula tiroides difusamente aumentada de tamaño.

IMPRESIÓN DIAGNÓSTICA:
Pequeños nódulos pulmonares bilaterales de naturaleza indeterminada. Bocio difuso.